TOMOGRAFÍA COMPUTADA DE TÓRAX

DESCRIPCIÓN DE HALLAZGOS:
Tráquea y bronquios permeables, de calibre conservado. Foco de condensación en el lóbulo inferior derecho, con broncograma aéreo, derecho, asociado a una imagen cavitada en la región central, esta última de 10 mm de diámetro, compatible con pequeño foco infeccioso. Leve derrame pleural izquierdo, con condensación y disminución de volumen del lóbulo inferior. No se observan nódulos pulmonares ni otros focos de condensación. Grandes vasos de configuración y calibre conservado. Corazón de tamaño normal. Linfonodos mediastínicos sin alteraciones. Vía venosa con extremo insinuado en aurícula derecha. Dilatación del esófago, con contenido líquido en su interior.

IMPRESIÓN DIAGNÓSTICA:
Condensación en el lóbulo inferior derecho, compatible con un foco infeccioso. Leve derrame pleural izquierdo. Atelectasia-condensación en el lóbulo inferior izquierdo.